Antecedentes:
Sospecha de tromboembolismo pulmonar. Se compara con tomografía del 8 de enero de 2019.

Hallazgos:
Artefacto por movimiento respiratorio. Adecuado contraste de la arteria pulmonar y sus ramas. No se observa defectos de llene sugerentes de trombos. Tronco arterial pulmonar de calibre normal, mide 26 mm. Aorta torácica de calibre conservado, con placas de ateroma parcialmente calcificadas parietales. Corazón aumentado de tamaño por dilatación de las cámaras izquierdas, además se observa aumento de grosor de la pared del VI. Calcificaciones en arterias coronarias. No se observa derrame pericárdico. Linfonodos mediastínicos normales. Pequeña hernia hiatal por deslizamiento. Derrame pleural laminar derecho y leve a izquierda. Vía aérea principal permeable. Engrosamiento de las paredes bronquiales e impactaciones mucosas de la vía aérea periférica. Moderado enfisema pulmonar centrolobulillar y paraseptal leve. Han aparecido focos de relleno alveolar de distribución parcheada que comprometen los lóbulos superiores, lóbulo inferior derecho y, en menor medida, el lóbulo medio. Nódulos pulmonares sólidos bilaterales de distintos tamaños y distribución aleatoria, descritos en tomografía previa y masa pulmonar en el lóbulo inferior derecho, sin cambios significativos. Secuelas de fracturas costales izquierda. Acuñamientos múltiples de cuerpos vertebrales dorsales medios e inferiores. Resección de gran parte del esternón.

Impresión:
Sin evidencias de tromboembolismo pulmonar. Aparición de focos de condensación bilaterales, sugerentes de neumonía multifocal. Dilatación de cámaras cardíacas izquierdas. Hipertrofia ventricular izquierda. Leve derrame pleural izquierdo. Masa pulmonar derecha y nódulos pulmonares bilaterales sin cambios significativos. Ateromatosis aortocoronaria. Hernia hiatal. Enfisema pulmonar.